HALLAZGOS:
Se logra adecuado contraste a nivel de arteria pulmonar y ramas segmentarias. Defectos de llene centrales compatibles con trombos en ramas lobares inferior derecha y para el lóbulo medio y en rama subsegmentaria apical de lóbulo superior derecho. Arteria pulmonar a nivel de la bifurcación de calibre normal. Cámaras cardiacas de tamaño normal, sin desviación de septo y con relación VD/VI menor a 1. Aorta de calibre normal. Traquea y bronquios principales permeables, con algunas secreciones en su lumen. Extensas opacidades de relleno alveolar asociadas a vidrio esmerilado en LID. Bandas atelectásicas en língula y LII. Pequeña condensación periférica lingular. Leve derrame pleural derecho. Linfonodos paratraqueales superiores e inferiores e hiliares derechos de hasta 9 mm. Linfonodos subcarinales calcificados. Vesícula biliar con al menos cuatro cálculos calcificados de hasta 5 mm.

IMPRESIÓN:
Tromboembolismo pulmonar de aspecto agudo lobar y subsegmentario derecho sin signos de sobrecarga ventricular derecha. Signos sugerentes de infarto - hemorragia pulmonar en lóbulo inferior derecho. Leve derrame pleural derecho. Colelitiasis.